Hallazgos: Árbol traqueo-bronquial principal permeable. Discreto engrosamiento de las paredes bronquiales. Algunas secreciones en los bronquios principales y la vía aérea periférica. No se observa imágenes de condensación ni nódulos sospechosos. Signos de enfermedad pulmonar intersticial caracterizada por engrosamiento del intersticio inter e intra lobulillar de distribución periférica bilateral, sin gradiente apicobasal, asociado a bronquiolectasias por tracción. No se observa panal. Enfisema centrolobulillar y paraseptal leve. Superficies pleurales y pericardio sin alteraciones. Grandes vasos mediastínicos de trayecto y calibre normal. Placas de ateroma calcificadas en la raíz aórtica, arco aórtico, aorta descendente y vasos supraaórticos. Línea corazón de tamaño normal. Calcificaciones en arterias coronarias. No se observa derrame pericárdico. No se observa linfonodos mediastínicos aumentados de tamaño. Esqueleto torácico sin lesiones traumáticas ni destructivas.
Impresión: Signos de enfermedad pulmonar intersticial difusa, con elementos de fibrosis. Leve enfisema pulmonar. Ateromatosis cálcica aórtica, coronaria y de vasos supraaórticos.